Informe de TC de tórax
Hallazgos: Árbol traqueo-bronquial principal permeable. No se observa focos de condensación. No se observan nódulos de aspecto sospechoso. Corazón de tamaño normal. No se observa derrame pericárdico. Grandes vasos mediastínicos sin cambios. No se observa engrosamiento ni derrame pleural. No se observa linfonodos mediastínicos ni hiliares aumentados de tamaño. Esqueleto torácico sin lesiones óseas traumáticas ni destructivas. Catéter de reservorio pectoral izquierdo, con su extremo distal en vena cava superior.
Impresión: Examen sin evidencias de diseminación torácica.